TC DE TÓRAX
HALLAZGOS: Árbol traqueo bronquial principal permeable. Se observa moderado derrame pleural a derecha y leve derrame pleural a izquierda, con algunos focos de relleno alveolar en la periferia del lóbulo inferior izquierdo. No se observa focos de condensación a derecha. Enfisema paraseptal y centroacinar bilateral, de predominio en lóbulos superiores. No se observan adenopatías mediastínicas. Corazón aumentado de tamaño. Aorta elongada, con dilatación aneurismática de la aorta descendente proximal, que alcanza hasta los 4,5cm de diámetro. Presenta calcificaciones parietales en el arco y raiz aórtica, y en el origen de sus ramas principales. Calcificaciones en origen de coronaria izquierda y en arteria descendente anterior.
IMPRESIÓN DIAGNÓSTICA: Derrame pleural bilateral, asociado a pequeños focos de relleno alveolar en lóbulo inferior izquierdo. Enfisema pulmonar bilateral. Aneurisma de la aorta descendente proximal. Cardiomegalia.